Informe de TC de tórax
Hallazgos: Árbol traqueobronquial principal permeable. Numerosas opacidades nodulares centrolobulillares, algunas de configuración tipo árbol en brote y focos de relleno alveolar en ambas bases pulmonares, con compromiso predominante del lóbulo inferior izquierdo. También se aprecian nódulos centrolobulillares en língula inferior. Se asocia engrosamiento bronquial difuso de los segmentos comprometidos. No se aprecia derrame pleural ni pericárdico significativo. Corazón de tamaño normal. Algunas calcificaciones en vasos coronarios. Grandes vasos mediastínicos de calibre conservado. Placas calcificadas en el arco y aorta descendente. Numerosos linfonodos mediastínicos menores de 10 mm. Esqueleto torácico sin lesiones infiltrativas evidentes. Lesión de 20 mm en el plano celular subcutáneo de la región dorsal alta parasagital derecha, con centro con densidad líquida, de aspecto quístico.
Impresión: Focos de relleno alveolar y nódulos centrolobulillares bilaterales de predominio en lóbulo inferior izquierdo, sugerentes de un proceso infeccioso-inflamatorio. Ateromatosis aortocoronaria. Lesión de aspecto quístico en región dorsal alta.